INFORME DE TC DE TÓRAX
DESCRIPCIÓN DE HALLAZGOS: Árbol tráqueo-bronquial principal permeable. Grandes vasos mediastínicos de calibre normal. Arteria subclavia derecha aberrante como variante anatómica. Placas calcificadas en arco aortico y arterias coronarias. No se observa defectos de llene sugerentes de trombo en el lecho arterial hasta ramas segmentarias. Los pequeños nódulos pulmonares no han variado de tamaño. No han aparecido nuevos nódulos pulmonares. No se observa derrame pleural. No se observa linfonodos mediastínicos aumentados de tamaño. Corazón de tamaño normal. Nódulo tiroideo izquierdo sin cambios (1,2 cm). Cateter de quimioterapia con su extremo distal en vena cava superior.
IMPRESIÓN: Nódulos pulmonares subcentimetricos, sin variaciones. Nódulo tiroideo sin variaciones. Arteria subclavia derecha aberrante.